Tomografía computada de tórax
Hallazgos: No se observan defectos de llene en el árbol arterial pulmonar compatibles con trombos. Tronco de la arteria pulmonar de 28 mm de diámetro. Relación VD/VI < 1. Ambos valores en rango normal. Grandes vasos mediastínicos sin alteraciones. No se observan linfonodos mediastínicos aumentados de tamaño. Silueta cardiaca aumentada de tamaño. Leve engrosamiento del espacio pleural posterosuperior del hemitórax derecho, con contenido adiposo. El árbol tráqueo-bronquial principal se observa permeable. Atelectasia del lóbulo medio y leve disminución de volumen del lóbulo superior derecho. Atelectasias lineales ebn Bronquiectasias cilíndricas en el segmento basal anterior, basal medial del lóbulo inferior derecho y algunas basales izquierdas. Disminución de calibre de los vasos en relación a áreas de mayor transparencia en ambas bases pulmonares, que pueden corresponder a zonas de atrapamiento aéreo . Pequeñas hernias diafragmáticas con contenido graso. Disminución de la densidad hepática.
Impresión diagnóstica: Examen sin hallazgos sugerentes de tromboembolismo pulmonar. Asilueta cardiaca aumentada de tamaño. Atelectasia del lóbulo medio. Bronquiectasias cilíndricas en ambos lóbulos inferiores. Signos sugerentes de enfermedad de la vía aérea periférica en los lóbulos inferiores. Esteatosis hepática.